TC de tórax
Hallazgos: Árbol traqueo-bronquial principal permeable. Neumotórax de leve cuantía apical, medial y anterior izquierdo. No se aprecia derrame pleural. Atelectasias lineales basales izquierdas. Pulmon derecho adecuadamente insuflado. No se observa imágenes de condensación. Nódulo pulmonar derecho de 4 mm (imagen 149), no sospechoso. Superficies pleural derecha sin alteraciones. Corazón de tamaño normal. Pericardio sin alteraciones, con pequeña cantidad de líquido en recesos pericárdicos. Grandes vasos mediastínicos de trayecto y calibre normales. No se observan linfonodos mediastínicos aumentados de tamaño. Fracturas lineales no desplazadas en arcos posteriores de la primera a la séptima costilla. Fracturas costales de rasgo simple cabalgadas en el aspecto lateral del cuarto y quinto arcos costales izquierdos. También pequeña fractura de rasgo simple en el aspecto lateral del sexto arco costal izquierdo, no desplazada. En relación a los focos de fractura se aprecia enfisema subcutáneo que se extiende por la pared torácica izquierda. No se identifican otras lesiones óseas traumáticas ni destructivas.
Impresión diagnóstica: Fracturas costales posteriores y laterales izquierdas, según lo descrito. Leve neumotórax izquierdo asociado. Enfisema de partes blandas de pared torácica izquierda.